Hallazgos:
Árbol traqueo-bronquial principal permeable. No se observa focos de condensación. Opacidad nodular en vidrio esmerilado de 6 mm en el segmento lateral del lóbulo medio (imagen 99). Bandas atelectásicas bibasales subsegmentarias. Superficies pleurales y pericardio sin alteraciones. Corazón de tamaño normal. Calcificaciones en vasos coronarios. Grandes vasos mediastínicos de trayecto y calibre normal. No se observan placas calcificadas en aorta ascendente. Troncos supraaórticos de configuración y calibre normal, sin calcificaciones parietales significativas. No se observan linfonodos mediastínicos mayores de 10 mm. Esqueleto torácico sin lesiones destructivas.

Impresión:
Ateromatosis coronaria. Nódulo subsólido en el lóbulo medio, se sugiere controlar en 6 meses.